HALLAZGOS:
Marcapasos en zona pectoral izquierda con electrodo en VD. Bandas atelectásicas en lóbulo medio, segmentos basales del lóbulo inferior derecho y língula. Foco de condensación en el lóbulo inferior izquierdo asociado a leve derrame pleural. Superficies pleurales de pericardio sin alteraciones. Corazón aumentado de tamaño a expensas de cavidades izquierdas. Grandes vasos mediastínicos de trayecto y calibre conservados. Aorta elongada con calcificaciones parietales. Calcificaciones de arterias coronarias. Se observan algunos linfonodos prominentes paratraqueales altos a derecha. Deformidad en cuña de algunos cuerpos vertebrales toracolumbares, asociado a algunos bordes escleróticos, con severa disminución del espacio articular. Marcada osteopenia. Fractura de cuerpos esternal y fracturas costales bilaterales

IMPRESIÓN:
Foco de condensación del LII compatible con neumonia. Pequeño derrame pleural izquierdo. Fractura esternal, fracturas costales y fracturas por aplastamiento de algunos cuerpos vertebrales. Ateromatosis aortocoronaria.